Descripción de hallazgos:
Árbol tráqueo-bronquial principal permeable. Grandes vasos mediastínicos de trayecto y calibre normal. Aorta ascendente 26 mm, descendente 17mm y tronco arteria pulmonar 23 mm de diámetro. Pulmones bien insuflados, se observa patrón difuso en vidrio esmerilado de predominio subpleural anterolateral en lóbulos superiores y posterolateral en lóbulos inferiores asociado a enfisema paraseptal y bronquiolectasias, sin imágenes de condensación ni nódulos. No se observa derrame pleural. No se observa linfonodos mediastínicos aumentados de tamaño. Corazón de tamaño normal.

Impresión:
Signos de enfermedad pulmonar intersticial secundario a patología de base. Enfisema paraseptal.